Tomografía computada de tórax
Antecedentes: Neoplasia gástrica operada.
Hallazgos: Tráquea y bronquios permeables Derrame pleural izquierdo leve con engrosamiento pleural asociado y atelectasia de aspecto crónico en el lóbulo inferior izquierdo. No se observan focos de condensación o nódulos mayores de 3 mm. Aorta torácica y arteria pulmonar de calibre conservado. Placas de ateroma en la pared aórtica. Corazón de tamaño normal. Leve derrame pericárdico. No se observan adenopatías hiliares o mediastínicas. Estructura ósea sin lesiones destructivas o infiltrativas. Marcada osteopenia y cambios degenerativos de columna.
Impresión diagnóstica: Derrame pleural izquierdo leve y atelectasia de aspecto crónico en el lóbulo inferior izquierdo.